Informe de TC de tórax
Hallazgos: Engrosamiento parietal concéntrico que compromete la aorta ascendente, el arco, el origen de los troncos supraaórticos y la aorta descendente, de discreta menor magnitud respecto a estudio previo. El engrosamiento mural se extiende hacia los vasos supraaórticos, sin cambios significativos respecto estudio previo. Compromiso de la arteria pulmonar del lóbulo inferior derecho de similar extensión que en estudio previo. No se observan flaps de disección, pseudoaneurismas, dilataciones aneurismáticas, segmentos de estenosis ni defectos de llenado sugerentes de trombos. Calcificaciones parietales en aorta y en troncos supraaórticos. Aorta ascendente de calibre normal, mide 35 mm. Dilatación de arterias bronquiales, de hasta 3.5 mm. No se observa linfonodos mediastínicos aumentados de tamaño. Corazón de tamaño conservado. No se observa derrame pericárdico. Vía aérea principal permeable. Ha disminuido la extensión del engrosamiento septal del lóbulo inferior derecho respecto a estudio previo. Resolución de nódulo pulmonar del lóbulo inferior derecho, descrito examen previo. Superficies pleurales sin alteraciones. Esqueleto torácico sin lesiones de aspecto agresivo.
Impresión diagnóstica: Enfermedad de Takayasu, sin cambios significativos respecto a estudio previo, sin signos de complicación.